TC de tórax
Descripción de hallazgos: Tráquea y bronquios permeables y de calibre normal. Moderado derrame pleural derecho. Condensación y atelectasia del lóbulo medio y segmentos basales del lóbulo inferior derecho. No se observan nódulos pulmonares. Ascenso del hemidiafragma derecho. Grandes vasos de calibre normal. Calcificaciones parietales aórticas. Adenopatías paracardíacas, la mayor de ellas de 25 mm. Adenopatía subcarinal, de estructura heterogénea de 29 mm. No se observan lesiones óseas.
Impresión diagnóstica: Moderado derrame pleural derecho. Atelectasia del lóbulo medio y segmentos basales del lóbulo inferior derecho asociado al derrame y el ascenso diafragmático. Adenopatías subcarinal y paracardíacas compatibles con compromiso secundario.